Hallazgos:
Tráquea y bronquios de calibre normal, permeables. No se observa lesiones nodulares pulmonares mayores de 5 mm ni áreas de condensación. No hay evidencias de derrame pleural. Corazón de tamaño normal. Calcificación en el anillo mitral. Arteria pulmonar de calibre conservado. Aorta de calibre normal. Tiroides aumentada de tamaño, con densidad heterogénea. No se observa adenopatías mediastínicas. Han aparecido linfonodos retropectorales y axilares izquierdos levemente aumentados de tamaño, de hasta 8 mm. No se han agregado lesiones óseas. Pequeña calcificación mamaria derecha.

Impresión:
Pequeñas adenopatías retropectorales y axilares izquierdas, inespecíficas. Bocio.